HALLAZGOS:
Árbol traqueobronquial principal permeable. Escasas secreciones de aspecto mucoso traqueales. Engrosamiento de la vía aérea periférica y bronquioloectasias bibasales. Masa pulmonar sólida periférica lingular de 31 x 27 mm, de contornos espiculados retrae la superficie pleural e invade la se estructuras broncovasculares adyacentes. Nódulos pulmonares izquierdos calcificados, menores de 3mm, benignos. Nódulo pulmonar derecho calcificado (imagen 287) en el segmento posterior del LID. No se observa foco de condensación. Enfisema centroacinar y paraseptal leve en lóbulos superiores. Opacidades pulmonares posteriores bilaterales, de aspecto hipoventilatorio. Superficies pleurales y pericardio sin alteraciones. Corazón de tamaño normal. Grandes vasos mediastínicos de trayecto y calibre normales. El tronco de la arteria pulmonar mide 27mm. Ateromatosis de vasos supraaórticos, aorta y arterias coronarias. Linfonodos supraclaviculares izquierdos de hasta 9mm. Linfonodo subaórtico de 23 x 25 mm e hiliar izquierdo de 11mm. Adenopatía de 5 mm en cadena mamaria interna derecha. Fracturas de arcos costales anterolaterales de la 3° a la 8° costilla derechas, con signos de consolidación en evolución y secuelas de fracturas del arco costal lateral de la 5° costilla izquierda. No se observa lesiones óseas de aspecto infiltrativo. Nódulos de schmorl en cuerpos vertebrales, y cambios degenerativos en columna dorsal. Calcificaciones tiroideas derechas.

IMPRESIÓN:
Masa pulmonar en LSI, de aspecto neoplásico. Adenopatías subaórtica, hiliar izquierda, mamaria derecha y supraclaviculares izquierdas, sugerentes de diseminación secundaria. Enfisema pulmonar leve. Ateromatosis de vasos supraaórticos y aortocoronaria.